Hallazgos:
Árbol traqueo bronquial principal permeable. En parénquima pulmonar se advierte atelectasia pasiva de segmentos posteriores de ambos lóbulos inferiores, áreas relleno alveolar en segmentos basales del lóbulo inferior izquierdo compatible con foco neumónico. Tubo pleural dirigido a tercio inferior a izquierda. Neumotórax izquierdo de leve cuantía. Derrame pleural bilateral, mayor a derecha, donde alcanza un espesor de 4 cm, a izquierda el espesor aproximado es de 15 mm. Aorta y arteria pulmonar de calibre conservado, válvula protésica aórtica. Corazón de tamaño normal. Leve derrame pericárdico. Electrodos de estimulación epicárdicos. No observo colecciones mediastínica ni retro esternal. Leve enfisema de las partes blandas del cuello a izquierda. Moderado edema del tejido celular subcutáneo y partes blandas visibles. Leve ascitis en cortes de abdomen.

Impresión:
Focos de relleno alveolar en lóbulo inferior izquierdo. Derrame pleural bilateral, sin evidente realce de las hojas pleurales ni signos de loculación. Leve neumotórax a izquierda.